Tomografía computada de tórax

Hallazgos:
Vía aérea central permeable. No se observa focos de condensación ni nódulos sospechosos. Superficies pleurales sin alteraciones. Corazón de tamaño normal. No se observa derrame pericárdico. Grandes vasos mediastínicos permeables y de calibre normal. Tronco de la arteria pulmonar mide 22 mm. No se observa adenopatías mediastínicas. Mama axilar derecha. Ángulo hepático del colon alcanza la cúpula diafragmática y rechaza el hígado a posterior, como variante. Esqueleto torácico sin lesiones de aspecto agresivo.

Impresión:
Sin hallazgos patológicos.